Tomografía computada de tórax

Hallazgos:
Árbol traqueo-bronquial permeable. No se observa un foco de condensación. Nódulo de 4 mm subpleural en segmento anterior del lóbulo superior izquierdo (imagen 75). Pequeño nódulo de 2 mm en segmento anterior de lóbulo superior derecho (imagen 105). Otros dos nódulos de 3 mm en segmento basal posterior (Imagen 186 y 231). Nódulo parcialmente calcificado de 12 mm a nivel de la língula, benigno Superficies pleurales y pericardio sin alteraciones. Corazón de tamaño normal. La relación VD - VI es menor de 1. En el territorio vascular pulmonar se observan defectos de llene central en ramas segmentarias bilaterales compatibles con trombos.. Tronco de la arteria pulmonar de 28 mm. Resto de vasos mediastínicos en el trayecto y calibre normales. No se observa linfonodos mediastínicos aumentados de tamaño. Esqueleto torácico sin lesiones traumáticas ni destructivas. Cambios degenerativos en columna dorsal.

Impresión:
Hallazgos compatibles con tromboembolismo segmentario bilateral, sin signos de sobrecarga derecha. Pequeños nódulos pulmonares bilaterales de naturaleza indeterminada.